Informe de TC de tórax
Hallazgos: Aorta torácica de calibre y trayecto conservados en todos sus segmentos, sin alteraciones parietales significativas. No se identifican flap de disección, hematomas intramurales ni imágenes sugerentes de seudoaneurismas. Tronco vasculares supraaórticos permeables, de calibre y configura se normal. Normal origen de los vasos coronarios. Tronco de la arteria pulmonar se encuentra dilatada, mide 34 mm de diámetro. En segmentos evaluables del árbol arterial pulmonar no se observan defectos de llene compatibles con trombos. Cámaras cardiacas de tamaño conservado, con relación VD/VI < 1. No se identifican trombos intracavitarios. Segmento Medida (mm) Anillo valvular aórtico 28 Porción sinusal 40-40-42 Unión sino-tubular 33 Aorta ascendente proximal 34 Aorta ascendente distal 29 Arco aórtico transverso 24 Arco aórtico distal 25 Istmo 24 Aorta descendente 23 Aorta infradiafragmática 23 Aorta a la altura del tronco celíaco 23 Aorta a la altura de la arteria mesentérica superior 21 Aorta a la altura de las arterias renales 20 Aorta infrarrenal visible 18 Árbol traqueo-bronquial principal permeable. No se observan imágenes de condensación ni nódulos sospechosos. Superficies pleurales y pericardio sin alteraciones. No se observan linfonodos mediastínicos aumentados de tamaño. Esqueleto torácico sin lesiones traumáticas ni infiltrativas evidentes.
Impresión: Leve dilatación de la porción sinusal de la raíz aórtica. Aorta torácica de calibre normal. Dilatación del tronco de la arteria pulmonar. No se identificaron defectos de llene en el árbol arterial pulmonar sugerentes de trombos.